Tomografía computada de tórax
Descripción de hallazgos: Examen técnicamente adecuado con buena opacificación de la arteria pulmonar y sus ramas. Defecto de llene en rama de la arteria pulmonar subsegmentaria basal anterior de lóbulo inferior derecho. Aumento del diámetro del tronco de la arteria pulmonar, mide hasta 38 mm. Cámaras cardíacas de tamaño conservado con relación VD/VI menor a 1. En el lumen de la región infundibular del VD se observa una imagen nodular hipodensa de aproximadamente 12 mm. Leve derrame pericárdico. Aorta de calibre conservado, mide 34 mm en su segmento ascendente. No se observa linfonodos mediastínicos aumentados de tamaño. Ha disminuido la cuantía del neumomediastino. Tubo traqueal con su extremo distal a 4 mm de la carina, insinuado hacia el bronquio fuente izquierdo. Rotura traqueal sin cambios evidentes. Foco de condensación basal izquierdo con áreas hipodensas en su interior. Atelectasia bibasales. Zona en vidrio esmerilado en el lóbulo inferior derecho, sugerente de infarto - hemorragia pulmonar. Ha aumentado la cuantía del derrame pulmonar, actualmente bilateral de carácter leve a moderado. Sonda enteral avanzada por el esófago hasta el estómago. Ascitis leve. Bocio nodular.
Impresión: Tromboembolismo pulmonar subsegmentario basal derecho. Trombo intracavitario en VD. Derrame pleural bilateral leve a moderado. Foco de condensación del lóbulo inferior izquierdo. Disminución del gas mediastínico. Resto sin cambios significativos.